Informe de TC de tórax

Hallazgos:
Pulmones hipoinsuflados. Árbol tráqueo-bronquial principal permeable. Bronquiectasias cilíndricas por tracción en lóbulos superiores, medio e inferiores y engrosamiento del intersticio peribroncovascular. Numerosos focos de condensación del parénquima pulmonar y opacidades en vidrio esmerilado, bilaterales, predominantemente periféricas, con compromiso tanto de lóbulos superiores, medio e inferiores. El mayor compromiso se observa en el lóbulo inferior izquierdo. En algunas zonas las áreas de condensación tienen respecto subpleural. Densidades lineales irregulares en relación a los focos de condensación y vidrio esmerilado descritos. Engrosamiento pleural con placa calcificada en el aspecto póstero-lateral del hemitórax derecho. Mínimo derrame pleural bilateral. Pericardio sin alteraciones. Corazón levemente aumentado de tamaño. Grandes vasos mediastínicos de trayecto y calibre normales. Placas ateromatosas calcificadas parietales en aorta y arterias coronarias. Múltiples linfoadenopatías mediastínicas paratraqueales superiores retrotraqueales y subcarinales, e hiliares mayor a derecha, de hasta 15 mm. Esqueleto torácico sin lesiones traumáticas ni destructivas evidentes.

Impresión:
Condensación multifocal y áreas de opacidad en vidrio esmerilado bilaterales y de distribución periférica que plantean el diagnóstico diferencial entre una neumonía organizada y neumonía eosinofílica crónica. El foco de relleno alveolar de mayor tamaño en el lóbulo inferior izquierdo puede estar en el mismo contexto inflamatorio o corresponder a un compromiso infeccioso. Placa pleural calcificada derecha aspecto residual. Ateromatosis aórtica y de vasos coronarios.